Informe de TC de tórax
Hallazgos: Vía aérea principal permeable. No se observa focos de condensación ni nódulos pulmonares de morfología sospechosa, tampoco derrame pleural. Tiroides aumentada de tamaño, con nódulos bilaterales. Grandes vasos mediastínicos permeables y de calibre conservado. Calcificaciones parietales en la aorta descendente. Corazón de tamaño normal. Leve derrame pericárdico. No se observaron adenopatías, algunos linfonodos menores de 10 mm adyacentes al esófago distal y en el hilio izquierdo de 7 mm. Hernia hiatal por deslizamiento, con ascenso de fondo y parte del cuerpo gástrico al tórax, produce compresión de la vena cava inferior y desplazamiento hacia anterior de la aurícula izquierda. Sin lesiones óseas de carácter destructivo.
Impresión diagnóstica: Hernia hiatal, según lo descrito. Bocio nodular. Leve derrame pericárdico. Ateromatosis aórtica.